Informe de TC de tórax

Hallazgos:
Árbol tráqueo bronquial principal permeable. No se observan imágenes de condensación no nódulos sospechosos. Derrame pleural izquierdo leve a moderado. Atelectasias subsegmentarias basal izquierda y atelectasia pasiva asociada el derrame. Pericardio sin alteraciones. Corazón de tamaño normal. Grandes vasos mediastínicos de trayecto y calibre conservado. Linfonodo periaórtico de 8 mm y otros en la ventana subaórtica de leve menor tamaño. Adenopatías paracardíacas, la mayor de ellas de 7 mm. Esqueleto torácico sin lesiones óseas traumáticas ni destructivas.

Impresión diagnóstica:
Leve a moderado derrame pleural izquierdo. Atelectasia pasiva del lóbulo inferior. Adenopatías periaórticas y paracardíacas.